Hallazgos:
Árbol traqueo-bronquial principal permeable. Persisten los signos de enfermedad pulmonar intersticial sin cambios significativos respecto a estudios previos. Persiste un patrón de atenuación en mosaico que sugiere atrapamiento aéreo sin cambios. No se observa focos de condensación, nódulos sospechosos ni aumento de las imágenes de aspecto fibroso. Superficies pleurales sin alteraciones. Leve derrame pericárdico. Ateromatosis aorto-coronaria. Corazón aumentado de tamaño. Calcificaciones del anillo mitral, de la válvula aórtica y de arterias coronarias. Gran CIA aproximadamente 25 mm, ubicada en el aspecto más inferior del septo, asociado a la inserción cavidad de la vena cava inferior en relación a dicho defecto, con aproximadamente 25% de su inserción hacia la aurícula izquierda. El seno coronario se observa indemne. No se identifican linfonodos mediastínicos aumentados de tamaño. Esqueleto torácico sin lesiones infiltrativas.

Impresión:
Enfermedad pulmonar difusa fibrosa, sin cambios. Comunicación interauricular tipo seno venoso inferior, Cardiomegalia. Ateromatosis aorto-coronaria.